TC de tórax

Hallazgos:
Examen técnicamente adecuado, con buena opacificación de la arteria pulmonar y sus ramas. Defectos de llene hipodensos centrales en ramas subsegmentarias del segmento basal posterior del lóbulo inferior derecho, apical del lóbulo superior izquierdo, lingular superior, y rama para los segmentos basales del lóbulo inferior izquierdo, todos compatibles con trombos agudos. Tronco de la arteria pulmonar de 21 mm de diámetro. Cámaras cardiacas de tamaño conservado, con relación VD/VI < 1. Pericardio sin alteraciones. La arteria subclavia izquierda tiene su origen en el arco aórtico, como variante. Restantes vasos mediastínicos de trayecto y calibre habitual. No se observan linfonodos mediastínicos aumentados de tamaño. Linfonodo de 6 mm en la cadena mamaria interna izquierda. Leve derrame pleural derecho. Árbol traqueo-bronquial principal permeable. Foco de condensación de morfología triangular y base pleural con centro hipodenso en el segmento basal posterior del lóbulo inferior derecho. Esqueleto torácico sin lesiones de aspecto agresivo.

Impresión:
Tromboembolismo pulmonar agudo bilateral subsegmentario, sin signos de sobrecarga ventricular derecha. Foco de condensación basal derecho, sugerente de infarto pulmonar. Leve derrame pleural derecho.